Hallazgos: Tráquea y bronquios de calibre normal, permeable. Leve engrosamiento bronquial, sin cambios. Discreto enfisema pulmonar paraseptal. Múltiples nódulos pulmonares bilaterales, algunos calcificados de predominio en ambos lóbulos superiores, sin cambios. Bandas pleuroparenquimatosas cicatriciales en ambos lóbulos superiores sin variación. Discreto mosaico perfusión difuso que pudiese traducir fenómenos de leve enfermedad de la vía aérea pequeña. Persiste compromiso reticular periférico subpleural bilateral, de predominio en ambos lóbulos inferiores, sin variación. No se han agregado áreas de condensación. No hay evidencias de derrame pleural. Corazón de tamaño normal. Arteria pulmonar de calibre conservado. Aorta de calibre trayecto normales. Persiste leve ateromatosis no calcificada sin cambios. Tronco vasculares supraaórticos permeables. No se han agregado adenopatías mediastino. Múltiples linfonodos calcificados. No se han agregado lesiones óseas.
Impresión: Leve enfermedad pulmonar intersticial difusa con incipientes área de fibrosis, sin variación significativa respecto del control previo. Nódulos pulmonares bilaterales algunos calcificados, estables.